TC de tórax
Hallazgos: Arbol traqueobronquial principal permeable. No se observan focos de condensación ni nódulos de aspecto sospechoso. No se observan lesiones de aspecto traumático en el parénquima pulmonar, tampoco se evidencia neumotórax. Pequeñas bulas apicales derechas de hasta 9mm. No se observa derrame pleural ni pericárdico. Cámaras cardíacas de tamaño normal. Grandes vasos mediastínicos de calibre normal. No se observan lesiones en arterias subclavias, hematomas ni evidencia de extravasación de contraste. No se identifican linfonodos mediastínicos aumentados de tamaño. Aumento de densidad del tejido subcutáneo pectoral derecho, compatible con área de contusión. Esqueleto óseo sin alteraciones evidentes.
Impresión: Foco de contusión subcutánea pectoral derecha. Pequeñas bulas apicales derechas.